Tomografía computada de tórax
Hallazgos: Aorta torácica de calibre y trayecto conservados en todos sus segmentos, sin dilataciones aneurismáticas, irregularidades parietales ni flap de disección. Tronco de la arteria pulmonar de 23 mm de diámetro. Corazón de tamaño normal. No se observan linfonodos mediastínicos aumentados de tamaño. No se observa derrame pleural ni pericárdico. Árbol traqueo-bronquial principal permeable. Pulmones adecuadamente insuflados, sin imágenes de condensación ni nódulos mayores a 6 mm. Esqueleto torácico sin lesiones.
Impresión diagnóstica: Examen negativo para síndrome aórtico agudo.